TOMOGRAFÍA COMPUTADA DE TÓRAX
ANTECEDENTES: Dolor torácico en estudio. HALLAGOS: Examen técnicamente adecuado, con buena opacificación de la arteria pulmonar y sus ramas. Defecto de llene subsegmentario central basal lateral del LID compatible con trombo. Tronco de la arteria pulmonar de 28 mm de diámetro. Cámaras cardiacas de tamaño conservado, con relación VD/VI < 1. Placas calcificadas coronarias. Mínima cantidad de líquido pericárdico. Aorta torácica permeable y de calibre normal, con placas de ateroma parcialmente calcificadas parietales, así como en el origen de la arteria subclavia izquierda. No se observa imágenes parietales hiperdensas ni flap de disección. Orígenes de los troncos supraaórticos, tronco celíaco, arteria mesentérica superior y arterias renales permeables. No se observan linfonodos mediastínicos mayores de 10 mm de diámetro. Árbol traqueo-bronquial principal permeable. Mínimas atelectasias lineales bibasales. No se observan imágenes de condensación ni nódulos sospechosos. Derrame pleural laminar derecho. Esqueleto torácico sin lesiones traumáticas ni infiltrativas evidentes.
IMPRESIÓN: Tromboembolismo pulmonar subsegmentario derecho sin signos de sobrecarga ventricular. Ateromatosis aortocoronaria y de troncos supraaórticos.